Descripción de hallazgos: Tráquea y árbol bronquial principal permeables. No se observan focos de condensación. En el segmento superior del lóbulo inferior derecho se observan dos nódulos sólidos, el mayor de 5 mm, de aspecto indeterminado. (imagen 118 y 136). Nódulo de 5 mm en lóbulo inferior derecho (imagen 108). Nódulo de 5 mm del lóbulo inferior izquierdo (imagen 160). Bandas atelectásicas a nivel de la língula. Superficies pleurales sin alteraciones. Corazón de tamaño normal. Pericardio sin alteraciones. Grandes vasos mediastínicos de trayecto y calibre normal. El tronco de la arteria pulmonar mide 26 mm. Ateromatosis de calcificada del arco aórtico y de la aorta descendente. No se observa linfonodos mediastínicos aumentados de tamaño. Nódulo tiroideo calcificado en el lóbulo izquierdo. Espondilosis dorsal. No se observan lesiones óseas agresivas.
Impresión diagnóstica: Nódulos pulmonares de naturaleza indeterminada. Ateromatosis aórtica.